Hallazgos: Árbol tráqueo-bronquial principal permeable. Tubo endotraqueal a 4.7 cm de la carina. Opacidad pulmonares difusas (condensación y vidrio esmerilado) mayor a derecha, se asocia a bronquiolectasias por tracción lo que sugiere etapa fibroproliferativa de SDRA. Moderado derrame pleural bilateral, mayor a derecha. Neumotórax izquierdo leve, con tubo pleural ingresando por hemitórax izquierdo. Grandes vasos mediastínicos de trayecto y calibre normal. Arteria pulmonar de calibre normal , mide 28 mm. Vía venosa ingresando por vena yugular derecha, cuyo extremo distal se ubica en vena cava superior. Linfonodos mediastínicos de hasta 12 mm de diámetro mayor. Corazón de tamaño normal. Esófago con sonda enteral avanzada hacia abdomen. Leve cantidad del quicio perihepático y periesplénico.
Impresión: Hallazgos compatibles con un síndrome de distress respiratorio, con algunos elementos que sugieren etapa fibroproliferativa. Moderado derrame pleural bilateral, mayor a derecha. Neumotórax izquierdo leve